TOMOGRAFÍA COMPUTADA DE TÓRAX

HALLAZGOS:
Árbol traqueo-bronquial principal permeable, con secreciones en tráquea distal y bronquio fuente derecho. Áreas parcheadas de vidrio esmerilado en LM, língula y segmento apicoposterior del LSI, asociado a algunas opacidades centrolobulillares en ambos lóbulos superiores. Leve derrame pleural bilateral, mayor a derecha, con atelectasias pasivas secundarias de lóbulos inferiores. Corazón de tamaño normal. Pericardio sin alteraciones. Grandes vasos mediastínicos de trayecto y calibre normales. Ateromatosis aorto-coronaria. No se observan linfonodos mediastínicos aumentados de tamaño. Múltiples lesiones líticas en arcos costales, cuerpos vertebrales, esternón y ambas escápulas, asociadas a componente de partes blandas, la de mayor tamaño en el 5° arco costal derecho de 49 x 35 mm y en la apófisis transversa izquierda de D12, de 27 mm, esta última, con extensión al canal raquídeo y neuroforamenes D11 y D12 ipsilaterales. Fractura del cuerpo vertebral D7, sin compromiso del muro posterior, con masa de partes blandas que se al extiende al canal raquídeo, con aparente conflicto de espacio con las estructuras neurales. En el espacio graso extrapleural a nivel de D5, en situación paravertebral bilateral, se identifican otros nódulos con densidad de partes blandas de hasta 15 mm. Incidentalmente, se observan nódulos de similares características en el espacio pararrenal posterior derecho, de hasta 29 mm.

IMPRESIÓN DIAGNÓSTICA:
Múltiples lesiones líticas en esqueleto torácico, con componentes de partes blandas, asociado a nódulos extrapleurales y retroperitoneales, en contexto de diseminación de mieloma múltiple conocido. Opacidades pulmonares de aspecto inflamatorio-infeccioso. Leve derrame pleural bilateral, mayor a derecha. Se sugiere complementar estudio con RM de columna dorsal.